TC DE TÓRAX

HALLAZGOS:
Examen técnicamente adecuado, con buena opacificación de la arteria pulmonar y sus ramas. No se observan defectos de llene en el árbol arterial pulmonar compatibles con trombos. Tronco de la arteria pulmonar levemente aumentada de diámetro, mide 31 mm. Cámaras cardiacas de tamaño conservado, con relación VD/VI < 1. Algunas calcificaciones en el plano del anillo aórtico. Placas calcificadas en vasos coronarios y stents. Árbol traqueo-bronquial principal permeable. Parénquima pulmonar con extensas áreas de panalización, bronquiectasias y bronquiolectasias por tracción y retículo subpleural bilateral, de predominio periférico y basal. Comparativamente con examen previo reciente se observa aumento del vidrio esmerilado en ambos lóbulos inferiores, algo mayor a izquierda. La lesión quística de 23 mm del segmento apicoposterior del lóbulo superior izquierdo asociada a engrosamiento pleural irregular, no muestra cambios significativos, sin embargo se ha agregado leve derrame pleural ipsilateral. Adenopatías subcarinal derecha de 12 mm, sin cambios. No se identifican otros linfonodos mediastínicos mayores a 10 mm. No se observan lesiones óseas infiltrativas ni destructivas. Secuelas de fracturas antiguas en octavo y noveno arco costal posterior derechos.

IMPRESIÓN DIAGNÓSTICA:
Examen sin evidencias de tromboembolismo pulmonar. Enfermedad pulmonar difusa con patrón UIP, con leve aumento del vidrio esmerilado bibasal, que puede traducir un proceso inflamatorio infeccioso. Lesión quística pulmonar izquierda asociada a engrosamiento pleural irregular, que ha agregado leve derrame pleural. Considerar etiología inflamatoria infecciosa, no pudiendo descartar un origen neoplásico. Leve dilatación del tronco arteria pulmonar. Ateromatosis aortocoronaria.